Antecedentes:
Obs EPOC tabáquico. Examen preoperatorio de cirugía de revascularización miocárdica.

Hallazgos:
Tráquea y bronquios permeables, de calibre conservado. Leve engrosamiento bronquial bilateral. Tenue enfisema pulmonar de la regiones superiores. No se observan focos de condensación ni nódulos mayores de 3 mm. No se observa derrame pleural Aorta torácica de trayecto y calibre conservado. Placas de calcio en el cayado y troncos supraaórticos. Escasas placas de calcio en la raíz aórtica. En la región tubular ascendente de la aorta no se observan placas de calcio. El tronco de la arteria pulmonar mide 30 mm. Calcificaciones en arterias coronarias. Corazón de tamaño normal. No se observan adenopatías hiliares o mediastínicas. No se observan lesiones óseas destructivas.

Impresión:
Enfisema pulmonar leve. Aterosclerosis aórtica sogún lo descrito. Aterosclerosis coronaria.